Hallazgos:
Arbol traqueobronquial principal permeable. Numerosas densidades en vidrio esmerilado centrolobulillares en campo pulmonar izquierdo. Pequeños focos periféricos de relleno alveolar comprometiendo segmentos basales de ambos lóbulos inferiores y lingular inferior. Mínimo derrame izquierdo. Aorta elongada, con extensas calcificaciones. Arteria pulmonar levemente aumentada de calibre. Corazón globalmente aumentado de tamaño. No observo alteraciones pericárdicas. En los cortes que incluyeron abdomen se observa una voluminosa masa subhepática derecha.

Impresión:
Las opacidades centrolobulillares descritas a izquierda y los pequeños focos de condensación periféricos plantean como primera posibilidad una etiología infecciosa, posiblemente asociado a algún grado de edema intersticial. Leve derrame pleural izquierdo. Cardiomegalia importante. Masa abdominal de gran tamaño, caracterizar con tomografía computada dedicada.